HALLAZGOS:
Árbol traqueo - bronquial principal permeable. Pulmones adecuadamente insuflados. No se observa focos de condensación. Área de vidrio esmerilado periférica en segmento lateral de LM, posiblemente por ventilatoria. Tres nódulos paracisurales bilaterales, el mayor de 9 mm en cisura mayor izquierda (imagen 117), con aspecto de linfonodos intrapulmonares. No se observa nódulos pulmonares sospechosos. Pequeñas áreas de enfisema peribroncovasculares en lóbulo superior. No se observa derrame pleural ni pericárdico. Corazón de tamaño normal. Como variante anatómica se presenta arco aórtico bovino. Resto de grandes vasos mediastínicos de calibre y trayecto normal. No se observan linfonodos mediastínicos aumentados de tamaño. Espondilosis dorsal multisegmentaria. No se observa lesiones óseas traumáticas ni destructivas.

IMPRESIÓN:
Mínimo enfisema pulmonar.